Descripción de hallazgos: Árbol tráqueo-bronquial principal permeable. Grandes vasos mediastínicos de trayecto y calibre normal. Pulmones bien insuflados, sin imágenes de condensación. Nódulo de 2 mm en la periferia del segmento basal lateral del lóbulo inferior derecho. Nódulo de 3 mm en el segmento anterior del LSD. No se observa derrame pleural. No se observa linfonodos mediastínicos aumentados de tamaño. Corazón de tamaño normal. Aterosclerosis aórtica. Cambios degenerativos de la columna dorsal. Adenoma suprarrenal derecho de 16 mm.
Impresión: Pequeños nódulos pulmonares de naturaleza indeterminada.